TC DE TÓRAX

HALLAZGOS:
En el pulmón derecho persisten los dos nódulos descritos en estudio previo, de similar tamaño y características, ambos broncograma aéreo en su interior. Los bronquios visualizados en el espesor de estas lesiones se observan distorsionados y hay un tenue halo periférico de densidad en vidrio esmerilado que los rodea. Con uso de contraste endovenoso el nódulo del segmento apical del lóbulo superior derecho presenta captación significativa de medio de contraste. No han aparecido otros nódulos pulmonares. Persiste enfisema centrolobulillar y paraseptal descrito en estudio anterior. Grandes vasos de configuración y calibre normal. Ateromatosis aórtica y de arterias coronarias. Corazón de tamaño normal. Pericardio sin alteraciones. Linfonodos mediastínicos e hiliares normales.

IMPRESIÓN:
Nódulos pulmonares derechos de aspecto neoplásico que no presentan variaciones importantes al comparar con estudio previo. Su aspecto es sospechoso de corresponder a focos de adenocarcinoma. Enfisema pulmonar. Ateromatosis aórtica y de arterias coronarias.